Hallazgos:
En el territorio vascular pulmonar no se observan defectos de llene que sugieran tromboembolismo. El tronco de la arteria pulmonar principal mide 36 mm. Corazón aumentado de tamaño. Pericardio sin alteraciones. Electrodo de DAI en el VD. Arterioescleosis aórtica y de arterias coronarias. Linfonodos hiliares y mediastínicos normales. Traquea y bronquios permeables, de calibre normal. Moderado enfisema pulmonar centrolobulillar y paraseptal. Tenues opacidades en vidrio esmerilado, con numerosos nódulos de distribución peribronquial de similar tamaño, algunos con vidrio esmerilado periférico, inespecíficos, que sugieren cambios inflamatorios. No se observa derrame pleural.

Impresión:
Examen negativo para tromboembolismo pulmonar. Enfisema pulmonar moderado. Pequeñas opacidades nodulares peribronquiales, sugerentes de cambios inflamatorios distales. Cardiomegalia.